Tomografía computada de tórax

Hallazgos:
Árbol traqueo-bronquial principal permeable. Pulmones adecuadamente insuflados, sin imágenes de condensación ni nódulos sospechosos. Superficies pleurales y pericardio sin alteraciones. Corazón de tamaño normal. Grandes vasos mediastínicos de trayecto y calibre normales. Tronco de la arteria pulmonar mide 28 mm. No se observan linfonodos mediastínicos aumentados de tamaño, algunos se encuentran calcificados. Cambios degenerativos en esqueleto dorsolumbar, sin lesiones traumáticas ni infiltrativas evidentes. Incurvación escoliótica de columna dorsal de convexidad derecha. Tornillo de osteosíntesis en cabeza humeral derecha.

Impresión:
Examen sin hallazgos patológicos.